TC de tórax
Hallazgos: Vía aérea principal permeable. Dilatación de bronquios segmentarios basales bilateral. Pulmones adecuadamente insuflados, extensos vidrio esmerilado de predominio periférico y en lóbulos inferiores asociado a algunos focos de condensación también periféricos, en todos los lóbulos pulmonares. No se identifica derrame pleural ni neumotórax. Corazón de tamaño normal. Sin derrame pericárdico. Grandes vasos mediastínicos de trayecto y calibre normales. Adenopatías paratraqueales inferiores derechas de hasta 15 mm. No identifico lesiones óseas de aspecto agresivo en esqueleto torácico. Catéter reservorio en región pectoral izquierda, con extremo distal en la unión cavo-atrial. Implante mamario derecho. Cicatrices renales derechas.
Impresión: Neumonía multifocal, con patrón altamente sugerentes de COVID-19. Adenopatías paratraqueales inferiores derechas, de aspecto reactivo. Cicatrices renales derechas.